TOMOGRAFÍA COMPUTADA DE TÓRAX
HALLAZGOS: Aorta torácica permeable y de calibre normal en todos sus segmentos, presenta algunas placas de ateroma calcificadas y no calcificadas parietales. No se observa flap de disección ni hematoma intramural. Tampoco se observa puntos de extravasación del medio de contraste sugerentes de sangrado. No se observa defectos de llene en el árbol arterial pulmonar compatibles con trombos. Tronco de la arteria pulmonar de 28 mm de diámetro. Hipertrofia del VI conocida. No se observa focos de hipodensidad miocárdica. Válvula protésica endovascular aórtica impresiona bien posicionada, no se observa colecciones perivalvulares. Calcificaciones coronarias. Sonda marcapasos con extremo distal en el lumen del ápex del ventrículo derecho. Orígenes de las arterias coronarias, troncos supraaórticos, tronco celíaco y arteria mesentérica superior permeables, sin estenosis. No se observa linfonodos mediastínicos aumentados de tamaño. Pericardio sin alteraciones. No se observa derrame. Árbol traqueo-bronquial principal permeable. Ascenso de la cúpula frénica izquierda. Atelectasia basal lateral del lóbulo inferior izquierdo. No se observa imágenes de condensación ni nódulos sospechosos. Mínimo engrosamiento septal liso en el pulmón derecho. Esqueleto torácico sin lesiones.
IMPRESIÓN DIAGNÓSTICA: Hipertrofia ventricular izquierda. Ascenso diafragmático izquierdo. Atelectasias bibasales, mayores a izquierda. Ateromatosis aortocoronaria. Mínimos signos congestivos del pulmón derecho.